Tomografía computada de tórax
Hallazgos: Árbol traqueo-bronquial principal permeable. Leve engrosamiento bronquial difuso. No se observa imágenes de condensación. Pequeños nódulos subpleurales de 3 mm en segmentos superior del LII (imagen 171) y basal posterior de LID (imagen 217). Pequeño nódulo sólido de 2 mm en el segmento anterior del lóbulo inferior derecho (imagen 212). Moderado enfisema centrolobulillar y paraseptal con predominio en lóbulos superiores. Bandas atelectásicas de aspecto residual y bronquiectasia por tracción en segmento basal medial del lóbulo inferior derecho. Atelectasias en banda en segmento anterior del lóbulo inferior derecho. Pericardio sin alteraciones. No se observa derrame pleural. Pequeño defecto de fusión del aspecto posteromedial del hemidiafragma derecho, con ascenso de contenido adiposo, sin signos de complicación. Corazón de tamaño normal. Grandes vasos mediastínicos de trayecto y calibre normales. Placas calcificadas en cayado y aorta descendente y en la arteria subclavia izquierda. No se observan linfonodos mediastínicos aumentados de tamaño. Esqueleto torácico sin lesiones traumáticas ni infiltrativas evidentes. Disminución difusa de la densidad ósea.
Impresión: Moderado enfisema pulmonar. Pequeños nódulos pulmonares indeterminados. Ateromatosis aórtica y de vasos supra-aórticos. Pequeña hernia diafragmática derecha, sin signos de complicación.